Informe de TC de tórax

Hallazgos:
Se logra adecuado contraste a nivel de arteria pulmonar y ramas segmentarias. No se observan defectos de llene sugerentes de trombos. Aumento de calibre de la arteria pulmonar a nivel de la bifurcación, de hasta 34 mm. Cámaras cardiacas aumentadas de tamaño, sin desviación de septo y con relación VD/VI menor a 1. Marcapasos bicameral Árbol tráqueo-bronquial principal permeable. Resto de los grandes vasos mediastínicos de trayecto y calibre normal. Pulmones bien insuflados. Focos de condensación confluentes en el lóbulo inferior izquierda. Nódulo de 5 mm en segmento apico posterior del LSI. No se observa derrame pleural. No se observa linfonodos mediastínicos aumentados de tamaño.

Impresión diagnóstica:
Examen negativo para tromboembolismo pulmonar. Foco de condensacion en el lóbulo inferior izquierdo. Aumento de tamaño de cavidades cardiacas Pequeño nódulo de naturaleza indeterminada.